TC de tórax
Descripción de hallazgos: Aorta torácica de calibre normal, sin calcificación significativa en región sinusal ni en segmento ascendente. Presenta un diámetro máximo de 28 mm en aorta ascendente Troncos vasculares supraaórticos de calibre y configuración habitual. Corazón de tamaño normal. Extensas calcificaciones difusas en vasos coronarios. Pericardio fino, sin derrame ni adherencias fijas a la pared torácica. Distancia mínima del borde posterior del esternón al la pared del ventrículo derecho de 10 mm. No se aprecia derrame pleural. Tronco de la arteria pulmonar de calibre normal. Vía aérea central principal permeable. Pequeños traqueoceles en el aspecto posterolateral derecho, sin signos de complicación. No aprecio focos de condensación ni nódulos pulmonares sospechosos. Linfonodos mediastínicos de tamaño normal. Esqueleto torácico sin lesiones agresivas evidentes.
Impresión diagnóstica: Enfermedad ateromatosa vasos coronarios. Aorta torácica de calibre normal, sin calcificación parietal significativa en el segmento ascendente.